Hallazgos: Conexiones venosas sistémicas normales. Relación auriculo ventrícular y ventricular arterial concordantes. Válvula aórtica tricúspide. Las arterias coronarias emergen desde los senos correspondientes, sin alteraciones de su trayecto. Los diámetros de los segmentos aórticos (mm): Raiz aórtica Plano valvular : 26 mm Senos : 45 mm Unión sinotubular: 33 mm Aorta ascendente : 39 mm Arco : 33 mm Istmo : 29 mm Aorta descendente: 31 mm Aorta supradiafragmatica : 28 mm Árbol tráqueo-bronquial principal permeable. Tronco de la arteria pulmonar de calibre normal (29 mm). Pulmones bien insuflados, sin imágenes de condensación. Nódulo sólido paracisural de 9 mm en el segmento anterior del lóbulo superior derecho. No se observa derrame pleural. No se observa linfonodos mediastínicos aumentados de tamaño. Corazón de tamaño normal. Calcificaciones en arteria coronaria DA.
Impresión diagnóstica: Ectasia aórtica. Nodulo del lóbulo superior derecho de naturaleza indeterminada, posiblemente linfonodo intrapulmonar.